TC de tórax
Descripción de hallazgos: Árbol traqueobronquial principal permeable. Nódulos pulmonares derechos descritos previamente, sin cambios significativos (imagen 56 y 131). Otros nódulos pulmonares bilaterales menores a 4 mm, los de mayor tamaño con aspecto de linfonodos. Parénquima pulmonar sin imágenes de condensación. Superficies pleurales y pericardio sin alteraciones. La aorta ascendente mide 44 mm y el tronco de la arteria pulmonar 32 mm. Corazón de tamaño normal. No se observa linfonodos mediastínicos aumentados de tamaño. Linfonodo cervical inferior izquierdo levemente aumentado de tamaño. No se aprecia lesiones óseas traumáticas ni destructivas.
Impresión: Nódulos pulmonares sin cambios significativos.